TC de tórax

Hallazgos:
Tráquea y bronquios principales permeables. Nódulo de 20 mm. en el segmento basal medial del lóbulo inferior derecho, de leve mayor tamaño respecto a examen previo. No se observa otros nódulos ni condensaciones en el parénquima pulmonar. Bandas atelectásicas y fibrosas de aspecto cicatricial en lóbulos inferiores . El conglomerado de adenopatías subcarinales ha aumentado de tamaño, midiendo 31 mm. de diámetro mayor (anteriormente 24 mm.). El conglomerado de adenopatías hiliares ha aumentado de tamaño midiendo 17 mm. de diámetro mayor (anteriormente 13 mm.). Corazón de tamaño normal. No se observa derrame pericárdico ni pleural.

Impresión diagnóstica:
Nódulo pulmonar en lóbulo inferior derecho de leve mayor tamaño que en examen previo. Adenopatías subcarinales e hiliares derechas de mayor tamaño que en examen previo.